TC de tórax

Hallazgos:
Examen limitado por artefactos de movimiento, especialmente hacia los lóbulos superiores. Árbol traqueo-bronquial principal permeable. Ocupación de los bronquios basales del lóbulo inferior derecho por material de baja densidad, probablemente secreciones. Condensación con disminución de volumen, de densidad heterogénea, del lóbulo inferior derecho. Enfisema pulmonar moderado, heterogéneo, de distribución preferente centrolobulillar. Algunas áreas de vidrio esmerilado subpleurales bibasales. Derrame pleural bilateral, moderado a derecha y leve a izquierda, sin loculaciones. Mínimo derrame pericardico. Corazón aumentado de tamaño. Calcificación parietal severa del arco aórtico, aorta ascendente y los tres vasos coronarios. Calcificación leve de la válvula aórtica. Grandes vasos mediastínicos de trayecto y calibre normales. Adenopatías, paratraqueal superior derecha, y prevascular, de hasta 12 mm en su eje menor, de similares características que en estudio previo. Esqueleto torácico sin lesiones traumáticas ni infiltrativas evidentes. Catéter venoso ventral yugular derecho con su extremo distal en vena cava superior. Sonda enteral en esófago, con su extremo distal en el fondo gástrico.

Impresión:
Derrame pleural bilateral, moderado a derecha y leve a izquierda asociado a condensación del LID. Enfisema centrolobulillar asociado a áreas subpleurales de vidrio esmerilado, probablemente en contexto de enfermedad pulmonar intersticial por tabaco. Adenopatías paratraqueales y prevasculares, inespecíficas, de similares características que en estudio previo. Cardiomegalia y mínimo derrame pericardico. Ateromatosis calcificada coronaria, aortica y de vasos supraaórticos.